DESCRIPCIÓN DE HALLAZGOS:
Árbol traqueo-bronquial principal permeable. Pulmones sin imágenes de condensación. Dos nódulos sólidos de 3 y 2 mm en el segmento basal posterior del LID (imágenes 323 y 327). Nódulos sólidos de 2 mm en el segmento ápicoposterior del LSI (imagen 222) y en el segmento basal lateral del LII (imagen 413). Otro nódulo sólido de 4 mm en el segmento superior del LII (imagen 304). Leve enfisema paraseptal. Superficies pleurales y pericardio sin alteraciones. Corazón de tamaño normal. Grandes vasos mediastínicos de trayecto y calibre normales. No se observan linfonodos mediastínicos aumentados de tamaño. Adenopatías paracardiacas derechas de hasta 6 mm. Hernias diafragmáticas posteriores con contenido adiposo. Esqueleto torácico sin lesiones traumáticas ni infiltrativas evidentes.

IMPRESIÓN:
Pequeños nódulos pulmonares bilaterales, indeterminados. Leve enfisema pulmonar.